TC de tórax

Descripción de hallazgos:
Vía aérea principal permeable. No se observa imágenes de condensación. Áreas de enfisema paraseptal en el lóbulo superior izquierdo. Respecto a examen previo han disminuido las opacidades en vidrio esmerilado descritas y el compromiso intersticial intralobulillar. No se observa panalización. No se identifica derrame pleural ni neumotórax. Calcificaciones pleurales derechas, sin cambios. Grandes vasos mediastínicos de trayecto y calibre normales. Corazón levemente aumentado de tamaño, con crecimiento de la aurícula izquierda. No se observa linfonodos mediastínicos ni hiliares mayores de 10 mm. Reservorio de quimioterapia con catéter subclavio izquierdo, con extremo en vena cava superior.

Impresión:
Examen sin evidencias de compromiso secundario de su enfermedad de base. Signos de enfermedad pulmonar intersticial de menor cuantía que en exámenes previos. Leve enfisema pulmonar izquierdo.